Informe de TC de tórax
Hallazgos: Examen técnicamente adecuado, con buena opacificación de la arteria pulmonar y sus ramas. No se observan defectos de llene en el árbol arterial pulmonar compatibles con trombos. Tronco de la arteria pulmonar de 32 mm de diámetro. Cardiomegalia, con relación VD/VI < 1. Derrame pericárdico laminar. Aorta torácica de calibre conservado, con placas de ateroma mixtas marginales. . No se observan linfonodos mediastínicos aumentados de tamaño. Imagen ovalada con densidad de agua paratraqueal inferior derecha, sin cambios con respecto al estudio previo, puede corresponder a un receso pericárdico alto. Moderado a severo derrame pleural derecho. Árbol traqueo-bronquial principal permeable. Atelectasia subsegmentaria del lóbulo medio y del lóbulo inferior derecho. No se identifican focos de condensación ni nódulos pulmonares sospechosos. No se identifican lesiones óseas sustitutivas.
Impresión: Examen sin evidencias de tromboembolismo pulmonar. Cardiomegalia. Aumento del calibre del tronco arteria pulmonar. Moderado a severo derrame pleural derecho. Ateromatosis aórtica.